Tomografía computada de tórax

Hallazgos:
Se logra adecuado contraste a nivel de arteria pulmonar y sus ramas segmentarias. En la arteria segmentaria basal derecha se observa un defecto de llene endoluminal compatible con trombos, asociado a foco de condensación en segmento basal posterior, que puede corresponder a infarto pulmonar. Arteria pulmonar de calibre normal, mide hasta 22 mm de diámetro máximo. La relación ventrículo derecho - ventrículo izquierdo es menor a 1 y no se observa desviación del tabique interventricular hacia la izquierda. Aorta toráxica, troncos arteriales supra aorticos y arteria pulmonar de calibre normales y permeables. Corazón de tamaño normal, sin derrame pericardico. Árbol tráqueo-bronquial principal de calibre normal y permeable. Pulmones bien insuflados, presentan condensación atelectásica basal izquierda. No hay derrame pleural ni neumotórax. No se observa linfonodos mediastínicos mayores a 10 mm.

Impresión diagnóstica:
Hallazgos compatibles con tromboembolismo pulmonar en los segmentos descritos, asociado a área hiperdensa en lóbulo inferior derecho sugerente de infarto pulmonar. Condensación atelectásica basal izquierda.